Informe de TC de tórax

Descripción de hallazgos:
Árbol traqueo bronquial permeable. No se observan imágenes de condensación. Se observan múltiples nódulos en ambos campos pulmonares, algunos de ellos subsólidos. En el segmento ápico posterior del lóbulo superior izquierdo, se observa dos nódulos subsólidos de 6 mm (imagen 45), un nódulo de 3 mm (imagen 47) y de 4 mm (imagen 39); en el segmento superior del lóbulo superior izquierdo, se observa un nódulo en vidrio esmerilado puro de 7 mm (imagen 53); en segmento basal posterior del lóbulo inferior izquierdo, se observa nódulo sólido de 5 mm (imagen 89), y de 3 mm (imagen 95, 114); en la língula se observa un nódulo en vidrio esmerilado de 5 mm (imagen 65) y un nódulo de 2 mm (imagen 61); en el segmento anterior del lóbulo superior derecho se observa un nódulo de 5 mm (imagen 50); en el segmento basal anterior del lóbulo inferior derecho se observa un nódulo en vidrio esmerilado de 9 mm (imagen 85). Algunas imágenes de impactación mucosa bronquiolar bilaterales. Atelectasia subsegmentaria en el lóbulo superior izquierdo. Superficies pleurales y pericardio sin alteraciones. Corazón de tamaño normal. Grandes vasos mediastínicos de tamaño y calibre normales. No se observan linfonodos mediastínicos aumentados de tamaño. Esqueleto torácico sin lesiones traumáticas ni destructivas evidentes. Nódulo tiroideo izquierdo de 13 mm de diámetro.

Impresión diagnóstica:
Nódulos pulmonares bilaterales, el mayor de ellos de 9 mm en el segmento basal anterior del lóbulo inferior derecho, de aspecto sospechoso. Bandas atelectásicas subsegmentarias en el lóbulo superior izquierdo. Nódulo supra renal derecho. Nódulo tiroideo izquierdo.